DESCRIPCIÓN DE HALLAZGOS:
Adquisición en espiración. Moderado derrame pleural bilateral, con densidad de agua, a izquierda con contorno convexo en su borde superior. Calcificaciones pleurales en la superficie diafragmática bilateral, lóbulo medio y en el receso posterior a izquierda. Vía aérea principal permeable. Bronquiectasias varicosas en los segmentos apicales de los lóbulos superiores. Atelectasia parcial de los lóbulos inferiores. Focos de relleno alveolar y vidrio esmerilado parcheados en el lóbulo superior derecho. Leve enfisema pulmonar paraseptal. Grandes vasos mediastínicos con dilatación de la raíz aórtica, aorta ascendente, arco aórtico y de la aorta descendente proximal, hasta 48 mm en la porción ascendente. Calcificaciones parietales aórticas. Corazón con dilatación de la aurícula izquierda. No se observa derrame pericárdico. Calcificaciones en arterias coronarias. Marcapasos en región pectoral izquierda, con extremo de electrodos en orejuela derecha y tercio apical del VD. Catéter yugular derecho con extremo distal en vena cava superior. Leve ginecomastia bilateral. Sin lesiones óseas de carácter agresivo. Leve cantidad líquido libre peritoneal perihepático.

IMPRESIÓN:
Derrame pleural bilateral moderado, loculado a izquierda. Focos de condensación en lóbulo superior derecho. Calcificaciones pleurales que sugieren enfermedad pleural relacionada a asbesto. Aneurisma de aorta ascendente, arco aórtico y aorta descendente proximal. Ateromatosis aortocoronaria.